Hallazgos:
Estudio técnicamente adecuado, con buena opacificación de la arteria pulmonar y sus ramas. No se observa defectos de llenado sugerentes de trombos. Tronco de la arteria pulmonar mide 19 mm. Cámaras cardíacas de tamaño normal, con relación ventricular conservada. Grandes vasos mediastínicos de trayecto y calibre normal. Finas bandas parenquimatosas y vidrio subpleural en aspecto declive de lóbulos inferiores de aspecto hipoventilatorio. Resto sin cambios significativos que consignar.

Impresión:
Sin evidencia de tromboembolismo pulmonar.